Informe de TC de tórax
Hallazgos: Árbol traqueobronquial principal permeable. Se ha retirado el tubo traqueal. El presente estudio hay una mejor insuflación pulmonar, con resolución parcial de la atelectasia basal visible en estudio previo. Múltiples focos de relleno alveolar, vidrio esmerilado y opacidades centrolobulillares, distribuidas en ambos campos, más abundantes que en estudio previo. No se observan lesiones pulmonares cavitadas ni hipodensas sugerentes de absceso. Derrame pleural bilateral de menor cuantía que en examen previo. Principales vasos mediastínicos de calibre y trayecto normales. Ateromatosis cálcica aórtica. Se ha retirado un catéter venoso central yugular derecho. Catéter persistente subclavio izquierdo con extremo distal ubicado en aurícula derecha. Corazón de tamaño normal. Calcificaciones coronarias. Derrame pericárdico moderado, de similar cuantía que en examen previo. Adenopatía subcarinal, de15 mm. Nódulo tiroídeo izquierdo sin cambios. Esqueleto torácico sin lesiones traumáticas ni infiltrativas evidentes. Sonda enteral con extremo distal en antro gástrico.
Impresión diagnóstica: Extensa opacidad pulmonar multifocales, de aspecto inflamatorio-infeccioso, más extensas que en estudio previo. Derrame pleural bilateral de menor cuantía que en examen previo.